Informe de TC de tórax

Descripción de hallazgos:
Artefacto de movimiento que limita parcialmente la evaluación del examen, particularmente en la bases pulmonares. Vía aérea central permeable. Tubo de traqueostomía con extremo distal a 44 mm de la carina. Disminución global del vidrio esmerilado, así como de los focos de condensación previamente descritos. Persisten áreas vidrio esmerilado de menor densidad, de distribución peribroncovascular, asociadas a bronquiectasias por tracción en todos los lóbulos, cuya magnitud es significativamente mayor a los observado en examen previo. Además han aparecido bronquiolectasias por tracción de distribución difusa en ambos lóbulos inferiores, los que se observan con disminución de volumen, y en lóbulos superiores y medio, de predominio periférico y lateral. Se mantiene el engrosamiento septal en lóbulos superiores. No se identifica derrame pleural ni neumotórax. Grandes vasos mediastínicos de calibre normal. Catéter epicutáneo izquierdo con extremo distal en vena cava superior. Corazón de tamaño normal. No se observa derrame pericárdico. Adenopatía retrotraqueal de similar tamaño (12 mm), resto de linfonodos mediastínicos de menor tamaño. Adenopatías hiliares bilaterales. No se observan lesiones óseas de aspecto agresivo. Sonda enteral con extremo distal infradiafragmático.

Impresión:
Control de neumonía multifocal por COVID 19, con disminución de focos de condensación y densidad del vidrio esmerilado. Aparición de elementos de fibrosis pulmonar, de compromiso extenso, mayor en ambos lóbulos inferiores. Su reversibilidad o persistencia no es posible determinar en este control. Adenopatías hiliares y en el mediastino. Se sugiere controlar.